Informe de TC de tórax
Descripción de hallazgos: Se obtiene un adecuado contraste de la arteria pulmonar y sus ramas hasta el nivel segmentario Tronco de la arteria pulmonar permeable de calibre levemente aumentado, de hasta 30 mm. de diámetro. Se observan defectos de llene sugerentes de trombos en arteria para el segmento anterior del lóbulo superior derecho, arteria para el segmento basal posterior del lóbulo inferior derecho, arteria del segmento anterior del lóbulo superior izquierdo y en la bifurcación de la arteria para los segmentos língulares. Aorta de trayecto y calibre normal, con algunas placas de ateroma calcificado. Cavidades cardíacas de características habituales, con relación ventrículo derecho/ ventrículo izquierdo menor a 1. Adenopatía subcarinal de 12 mm. Tráquea y bronquios principales permeables. Condensaciones bibasales, asociado con leve derrame pleural bilateral. Ápices pulmonares con algunas áreas en vidrio esmerilado. En cortes abdominales altos, se identifica una imagen focal hepática hipodensa de 6, 5 mm, y una imagen nodular suprarrenal izquierda, que por su densidad (8 UH aproximadamente) podría corresponder a un adenoma.
Impresión: Hallazgos compatibles con tromboembolismo pulmonar bilateral, asociado a incipientes signos de hipertensión pulmonar. Condensaciones bibasales asociadas a leve derrame pleural bilateral. Nódulo suprarrenal izquierdo que podría corresponder a un adenoma.